Informe de TC de tórax
Descripción de hallazgos: Traquea y vía aérea central permeable, de calibre normal. Compromiso pulmonar difuso caracterizado por enfisema en los lóbulos superiores y panalización cortical en la periferia del lóbulo medio, língula y en mayor medida ambos lóbulos inferiores. En comparación con examen previo (tomografía computada año 2012) dicho compromiso difuso ha permanecido estable, sin variaciones significativas. Nodulo de 5 mm apicoposterior del LSI, sin variación desde marzo 2012. Nodulo de 2 mm en segmento superior del LII, tambien estable. Corazón de tamaño normal, pericardio levemente engrosado. Aorta calcificada. No observo derrame pleural ni neumotórax. Ganglios mediastínicos de hasta 10 mm de ubicación paratraqueal y subcarinal.
Impresión diagnóstica: Enfermedad pulmonar difusa con patron de enfisema asiciado a fibrosis, estable. Nodulos pulmonares que han permanecido estables desde marzo 2012.